TOMOGRAFÍA COMPUTADA DE TÓRAX
HALLAZGOS: Adecuado contraste de arteria pulmonar y ramas principales. No se observa defectos de llene sugerentes de trombo. Tronco de la arteria pulmonar de calibre normal mide 22,7 mm. Corazón de tamaño conservado con una relación VD /VI menor a 1. Aorta torácica permeable y de calibre normal. Aorta descendente mide 22 mm y descendente 15 mm. Árbol tráqueo bronquial principal permeable. Los focos de condensación ubicados en segmentos anterior de lóbulos del derecho y en segmentos basales del lóbulo inferior derecho han disminuido de tamaño. Se ha agregado una opacidad focal de aproximadamente 20 mm en segmento anterior del lóbulo superior derecho y un nódulo con halo en vidrio esmerilado de 14 mm ubicado en segmento lateral del lóbulo medio. Nódulo pulmonar sólido, el lóbulo inferior izquierdo sin cambios. Se observan algunas bandas atelectásicas en pulmón derecho en lóbulo superior y en el lóbulo inferior. No se observa derrame pleural. No se observa linfonodos mediastínicos aumentados de tamaño.
IMPRESIÓN: Sin evidencia de tromboembolia pulmonar aguda o cronica. Opacidades pulmonares focales de reciente aparición, posiblemente de naturaleza inflamatoria-infecciosa. Nódulos pulmonares izquierdos de naturaleza indeterminada.